Tomografía computada de tórax

Descripción de hallazgos:
Artefacto de movimiento respiratorio. Vía aérea principal permeable. Menor extensión y densidad de los focos de condensación en los lóbulos inferiores, actualmente predominando opacidades en vidrio esmerilado Estabilidad de los focos de vidrio esmerilado en el lóbulo superior derecho. Nódulo de 5 mm en el segmento medial del lóbulo medio (imagen 73), sin cambios. Se ha hecho evidente un nódulo de 6 mm en el segmento basal posterior del lóbulo inferior izquierdo (imagen 194). No se observa derrame pleural ni pericárdico. Corazón de tamaño normal. Tronco de la arteria pulmonar de 26 mm, sin cambios. Aorta y vasos arteriales supraaórticos permeables, de calibre normal, con ateromatosis. Aparición de defecto de llene en la vena braquiocefálica derecha. Se ha retirado el catéter yugular derecho. Adenopatías retrotraqueal y paratraqueal inferior derechas de 10 mm. No se identifican lesiones óseas de aspecto agresivo. Tiroides aumentada de tamaño con masa en el lóbulo derecho de 42 mm de longitud, sin cambios. Sonda gástrica con extremo distal en el cuerpo, sin variaciones.

Impresión:
Menor extensión y densidad de la ocupación del espacio aéreo en los lóbulos inferiores. Trombo en la vena braquiocefálica derecha de aspecto agudo. Adenopatías mediastínicas. Resto del estudio sin cambios.